Informe de TC de tórax
Hallazgos: Árbol traqueo-bronquial principal permeable. No se observan focos de condensación. Los nódulos pulmonares del LSD miden actualmente 4 mm (imagen 43) y 5 mm (imagen 74), sin cambios significativos respecto a estudio previo. En el segmento ápico-posterior del LSI persisten los 3 nódulos anteriormente descritos, de 7 mm (imagen 25), 7 y 8 mm (imagen 29), de bordes espiculados, sin variación significativa en este estudio. No han aparecido nuevos nódulos. Las opacidades reticulares asociadas a bronquiectasias por tracción del lóbulo inferior derecho y, en menor grado, del lóbulo inferior izquierdo, se mantienen sin cambios. No se observa panal. Superficies pleurales y pericardio sin alteraciones. Corazón de tamaño normal. Leve dilatación de la aorta ascendente, de hasta 42 mm. Resto de los vasos mediastinicos de calibre normal. No se observan signos de tromboembolismo pulmonar de este control. Linfonodos mediastínicos sin cambios. Esqueleto torácico sin lesiones traumáticas ni infiltrativas evidentes.
Impresión: Nódulos pulmonares bilaterales de naturaleza indeterminada, sin cambios significativos respecto a examen previo. Leve dilatación de aorta ascendente.